Tomografía computada de tórax
Descripción de hallazgos: Traquea y bronquios principales permeables. Neumotórax izquierdo en moderada cuantía, cuya distribución es mayor hacia la base pulmonar ipsilateral, asociado a extenso enfisema de partes blandas de la pared toraxica, que se extiende a la región cervical izquierda, y que a partir del tercio medio del tórax compromete la pared torácica derecha pared lateral y posterior de región abdominal bilateral. Fracturas costales desde la tercera a la sexta costilla izquierda a nivel de sus arcos posteriores. Fractura conminuta escapular izquierda , con rasgo principal transverso, infraespinoso. Foco de atenuación en vidrio esmerilado, en el segmento apicoposterior del lóbulo superior izquierdo, posiblemente en contexto de contusión. Opacidad basal izquierda, podria corresponder a contusión pulmonar o cambios atelectásicos. Leve cantidad de derrame pleural izquierdo. Corazón de tamaño normal. No hay derrame pericardico. No se observa adenopatías mediastínicas.
Impresión: Neumotórax izquierdo, asociado a marcado enfisema de pared toraxica Opacidades pulmonares, podrían corresponder a contusión. Leve cantidad de derrame pleural ipsilateral. Fracturas costales y de escapula a izquierda.